Descripción de hallazgos: Examen con artefacto de movimiento, lo que limita la calidad. Árbol traqueo-bronquial principal permeable. Múltiples infiltrados pulmonares nodulares irregulares de ubicación peribronquial, bilaterales, más evidentes en el LSD, de leve mayor cuantía que en examen previo. Se asocian a engrosamiento de septos interlobulillares, especialmente en lóbulos superiores, más evidente que en examen previo. Condensaciones atelectásicas subsegmentarias en ambas bases pulmonares, mayores que en examen previo. Derrame pleural bilateral, mayor a derecha, de mayor cuantía que en examen previo. Grandes vasos mediastínicos de trayecto y calibre normales. Calcificaciones parietales de la aorta torácica, troncos arteriales supraaórticos y arteria coronaria izquierda. Corazón levemente aumentado de tamaño. Linfonodos mediastínicos e hiliares levemente aumentados de tamaño, sin cambios significativos respecto a examen previo. Esqueleto torácico sin lesiones.
Impresión diagnóstica: Signos de edema pulmonar, de leve mayor cuantía que en examen previo. Derrame pleural bilateral, mayor que en examen previo. Leve aumento de tamaño de linfonodos mediastínicos e hiliares, sin cambios respecto a examen previo. Ateromatosis cálcica de la aorta, troncos arteriales supraaórticos y arteria coronaria izquierda.